Hallazgos: Árbol traqueo-bronquial principal permeable. Bronquiectasias por tracción, con áreas de vidrio esmerilado y retículo peribroncovasculares, de predominio en lóbulos inferiores, simétrico, respeta las bases. No se observa panal. Leve enfisema paraseptal. No se identifican focos de condensación ni nódulos sospechosos. No se identifica derrame pleural ni neumotórax. Corazón de tamaño normal, no se identifica derrame pericárdico. Calcificación de arterias coronarias con dilatación aneurismática parcialmente trombosado en el origen de la arteria coronaria derecha y signos de cirugía de revascularización miocárdica. Grandes vasos mediastínicos de trayecto y calibre normales. Leve ateromatosis aórtica. Linfonodos mediastinicos de tamaño normal. Esternotomía en línea media con alambres metálicos continuos. Electrodos epicárdicos. Cambios degenerativos de la columna dorsal. No identifico lesiones óseas traumáticas ni destructivas. Imágenes de aspecto quístico renales bilaterales de hasta 30 mm, una a derecha con contenido denso. Divertículos de colon, sin signos de complicación.
Impresión diagnóstica: Enfermedad pulmonar intersticial difusa con componente fibrótico, inconsistente con UIP. Por sus características puede corresponder a neumonia intersticial no específica (NSIP). Leve enfisema pulmonar. Calcificación de arterias coronarias y signos de revascularización miocárdica.